Tomografía computada de tórax

Descripción de hallazgos:
Tráquea y bronquios principales permeables. Pulmones adecuadamente insuflados. No se observan focos de condensación. No se observa nódulos pulmonares sospechosos, mayores de 4 mm de diámetro. Leves cambios fibróticos periosteofitos en el segmento basal medial del lóbulo inferior derecho. Pleura y pericardio normal. Corazón de tamaño normal. Grandes vasos mediastínicos de calibre y trayecto conservado. Calcificaciones en arco aórtico, coronarias y ramas supra aórticas. No se observa linfonodos mediastínicos aumentados de tamaño. Esqueleto torácico sin lesiones infiltrativas ni traumáticas evidentes.

Impresión diagnóstica:
Ateromatosis cálcica de aorta coronas y ramas supra aórticas.